TC de tórax
Hallazgos: Tráquea y bronquios principales permeables. Pulmones adecuadamente insuflados. No se observan focos de condensación. Atelectasias lineales bibasales. En el lóbulo superior izquierdo se observa mínimo enfisema paraseptal y una bula de 13 mm. Se observa nódulo pulmonar de 5 mm en el segmento lateral basal derecho y otro en el LII de 3 mm a este mismo nivel (imagen 240). Corazón de tamaño normal. Grandes vasos mediastínicos de calibre y trayecto conservado. Linfonodos hiliares y mediastínicos de tamaño normal. En los cuerpos vertebrales torácicos y lumbares que muestra este examen se observa múltiples lesiones líticas y blásticas, con predominio de las líticas, que impresionan corresponder a metástasis. En el riñón izquierdo se observa masa renal heterogénea de 33 mm.
Impresión diagnóstica: Lesiones en esqueleto óseo torácico compatibles con metástasis. Pequeños nódulos pulmonares en lóbulos inferiores de naturaleza indeterminado. Mínimo enfisema pulmonar.